INFORME DE TC DE TÓRAX
HALLAZGOS: En el territorio vascular pulmonar no se observan defectos de llene que sugieran tromboembolismo. El tronco de la arteria pulmonar principal mide 24 mm. Corazón aumentado de tamaño. La relación ventrículo derecho-ventrículo izquierdo es menor de 1. Aorta torácica y grandes vasos supraaórticos de trayecto y calibre normal. Placas de ateroma calcificadas en la pared aórtica. Linfonodos hiliares y mediastínicos de tamaño normal. Tráquea y bronquios permeables. Moderado derrame pleural bilateral simétrico. Condensación atelectásica en ambos lóbulos inferiores asociado a un derrame. Cambios fibrosos en el lóbulo superior izquierdo. Enfisema pulmonar de predominio centro lobulillar.
IMPRESIÓN DIAGNÓSTICA: Examen negativo para tromboembolismo pulmonar. Moderado derrame pleural bilateral. Enfisema pulmonar.